TOMOGRAFÍA COMPUTADA DE TÓRAX
HALLAZGOS: Examen con artefacto de movimiento respiratorio y adquisición en espiración. Árbol traqueo-bronquial principal permeable. No se observa imágenes de condensación ni nódulos sospechosos. Leve enfisema centrolobulillar. No se observa derrame pleural. Pericardio sin alteraciones. Corazón de tamaño normal. Grandes vasos mediastínicos de calibre normales, con elongación de los troncos supraaórticos. Ateromatosis cálcica aortica y coronaria. No se observa linfonodos mediastínicos aumentados de tamaño. Esqueleto torácico sin lesiones traumáticas ni destructivas.
IMPRESIÓN: Enfisema centrolobulillar leve. Ateromatosis cálcica aortocoronaria.